Antecedentes:
Enfermedad pulmonar difusa, sospecha de tromboembolismo pulmonar.

Hallazgos:
Adecuado contraste de la arteria pulmonar y sus ramas principales. No se observa defectos de llene sugerentes de trombos. Tronco de la arteria pulmonar de calibre normal. Corazón de tamaño conservado. No se observa derrame pericárdico. Aorta torácica de calibre conservado, con placas de ateroma calcificadas. No se observa adenopatías mediastínicas. No se observa derrame pleural. Vía aérea principal permeable. No se observa focos de condensación. Opacidades reticulares pulmonares bilaterales periféricas de predominio basal, acompañadas de engrosamiento septal liso, vidrio esmerilado y algunas bronquiolectasias y bronquiectasias por tracción. No se observa panal. No se identifica nódulos pulmonares sospechosos. Esqueleto torácico sin lesiones de tipo infiltrativo.

Impresión:
Sin evidencias de tromboembolismo pulmonar. Enfermedad pulmonar difusa con fibrosis, con patrón de UIP. Ateromatosis aórtica.